TC de tórax
Hallazgos: Árbol traqueo-bronquial principal permeable. Persisten las bandas de retracción parenquimatosa de aspecto cicatricial en el lóbulo superior izquierdo, sin cambios. Nódulo descrito en ángulo costofrénico derecho sin cambios, mide 6 mm. Superficies pleurales y pericardio sin alteraciones. Silueta cardíaca de tamaño normal. Leve ateromatosis aórtica. Grandes vasos del mediastino de configuración habitual. El tronco de la arteria pulmonar mide 28 mm. No observo linfonodos mediastínicos aumentados de tamaño. Estructura ósea del tórax sin lesiones destructivas. Pequeña hernia hiatal por deslizamiento. Hallazgos: Nódulo pulmonar basal derecho sin cambios. Cicatrices parenquimatosas del lóbulo superior izquierdo.